INFORME DE TC DE TÓRAX

HALLAZGOS:
Arbol tráqueo bronquial principal permeable. Corazón de tamaño normal. Aorta de calibre conservado, con algunas calcificaciones parietales. Derrame pericárdico de gran cuantía. Se observan bandas atelectásicas en segmentos basales izquierdos, asociados a extensa calcificación de la pleura. Atelectasia del segmento lateral del lóbulo medio derecho, secundaria a compresión por derrame pericárdico. Opacidad nodular en vidrio esmerilado de 10 mm en el segmento superior del lóbulo inferior izquierdo. No se observa derrame pleural ni neumotórax. Tronco de la arteria pulmonar y sus ramas principales sin alteraciones. No se observan adenopatías hiliares ni mediastínicas.

IMPRESIÓN DIAGNÓSTICA:
Gran derrame pericárdico. Nódulo en vidrio esmerilado del segmento mencionado cuya naturaleza no se puede precisar. Placa pleural izquierda calcificada.